TC de tórax

Hallazgos:
Examen técnicamente adecuado, con buena opacificación de la arteria pulmonar y sus ramas. No se observan defectos de llene en el árbol arterial pulmonar compatibles con trombos. El tronco de la arteria pulmonar mide 27 mm. de diámetro. Cámaras cardíacas de tamaño conservado, con relación VD-VI menor a 1. Grandes vasos mediastínicos sin alteraciones. No se observan linfonodos mediastínicos aumentados de tamaño. Leve derrame pleural a derecha y moderado a izquierda. Con densidad de agua, sin signos de loculación. Atelectasia pasiva casi completa del lóbulo inferior izquierdo y subsegmentaria del lóbulo inferior derecho. No se observan focos de condensación ni nódulos sospechosos. Leve derrame pericárdico. Árbol bronquial principal permeable. Esqueleto torácico sin lesiones traumáticas ni infiltrativas evidentes.

Impresión diagnóstica:
Examen sin evidencias de tromboembolismo pulmonar. Derrame pleural bilateral, mayor a izquierda, sin signos de loculación. Leve derrame pericárdico.